Tomografía computada de tórax

Descripción de hallazgos:
Artefacto por movimiento cardíaco, que degrada la calidad del estudio. Adecuado contraste de la arteria pulmonar y sus ramas principales. No se observa defectos de llene sugerentes de trombos. Tronco arterial pulmonar de calibre normal, mide 27 mm. Corazón de tamaño normal, con una relación VD/VI menor de 1. Calcificaciones en arterias coronarias. No se observa derrame pericárdico. Aorta de calibre normal. No se identifica adenopatías mediastínicas. Algunos linfonodos hiliares calcificados. No se observa derrame pleural. Vía aérea principal permeable. Opacidades nodulares calcificadas con discreta retracción del parénquima adyacente en el lóbulo superior derecho, la mayor de aproximadamente 14 mm (imagen 117), de aspecto residual. No se observa nódulos sospechosos. Atelectasias subsegmentarias en lóbulo inferior derecho y língula. Esqueleto torácico sin lesiones destructivas.

Impresión:
Sin evidencias de tromboembolismo pulmonar. Ateromatosis coronaria.